TC de tórax
Hallazgos: Masa pulmonar sólida en el segmento superior del lobulo inferior derecho de 7 x 4.6 cms que engloba la arteria interlobar derecha, ocluye el bronquio interlobar derecho e invade mediastino, infiltrando esófago y vena pulmonar inferior derecha. Presenta amplio contacto con la pared posterior de la aurícula izquierda a la cual desplaza. Enfisema centrolobulillar. Opacidades reticulares perifericas bibasales asociadas a bronquiectasias de tracción compatibles con fibrosis. Área de condensación periferica en segmentos basales del LID. Escaso derrame pleural a derecha. Linfonodos mediastinicas mayores de 10 mm pretraqueales y aortopulmonares. Corazón de tamaño normal. Esófago con sonda en su interior presenta infiltración difusa de su pared por esta masa pulmonar a nivel de su tercio distal, con recuperación de su pared hacia mas distal.
Impresión: Masa pulmonar derecha central con invasión mediastínica. Enfisema pulmonar. Leve derrame pleural derecho Adenopatías mediastinicas.